TC de tórax

Descripción de hallazgos:
Ascenso del hemidiafragma derecho, sin cambios. Árbol traqueobronquial principal permeable. No se observan imágenes de condensación ni nódulos. Quiste aéreo de 11 mm en segmento basal posterior del lóbulo inferior derecho, inespecífico, sin cambios. Superficie pleural y pericárdica sin alteraciones. No se observa derrame pleural. Corazón de tamaño normal. Grandes vasos mediastínicos de calibre trayecto normales. Pequeñas placas ateromatosas calcificadas aisladas en aorta. Linfonodos paratraqueales inferiores bilaterales hasta 10 mm, sin cambios. No se observan lesiones óseas traumáticas ni destructivas. Cambios degenerativos de columna dorsal. Pequeña hernia hiatal.

Impresión:
Examen sin evidencia de diseminación secundaria. Ateromatosis aortica. Espondilosis dorsal.